TC DE TÓRAX

HALLAZGOS:
Árbol traqueo-bronquial principal permeable. Pulmones adecuadamente insuflados, sin imágenes de condensación. Han aparecido numerosos nódulos pulmonares bilaterales de distintos tamaño y distribuidos al azar, los mayores de hasta 7 mm ubicados en el lóbulo inferior izquierdo y lingula. Bandas cicatriciales en el lóbulo inferior derecho. Superficies pleurales y pericardio sin alteraciones. Corazón de tamaño normal. Grandes vasos mediastínicos de trayecto y calibre normales. Adenopatías cervicales inferiores izquierdas, la mayor de ellas de 13 mm. Foco esclerótico en el cuerpo vertebral de T 7 inespecífico. Espondilosis dorsal. Catéter de quimioterapia infraclavicular derecho, con extremo distal en aurícula derecha,

IMPRESIÓN:
Nódulos pulmonares bilaterales de aparición reciente, compatibles con metástasis. Adenopatías cervicales inferiores izquierdas. INFORME PACIENTE PROTOCOLO SEGÚN RECIST V 1.1 LESIONES TARGET NO LESIONES NO TARGET Nº Órgano Subsitio 1 Pulmón Bilat. LII (mayor diámetro) Presente 2 Cervical Inferior izq Presente Ä Ausente Ä LESIONES NUEVAS NO